Tomografía computada de tórax
Hallazgos: Se obtiene contraste adecuado del tronco de la arteria pulmonar y ramas hasta nivel segmentario. No se observa imágenes de trombo. Cámaras cardiacas de tamaño normal. Relacion VD/VI menor a 1. Árbol tráqueo-bronquial principal permeable. Grandes vasos mediastínicos de trayecto y calibre normal. Como variante anatomica se observa vena cava izquierda escasamente desarrollada que desemboca en seno coronario. Pulmones bien insuflados, sin imágenes de condensación ni nódulos. No se observa derrame pleural. No se observa linfonodos mediastínicos aumentados de tamaño.
Impresión: Sijn evidencias de tromboembolia pulmonar.